Tomografía computada de tórax

Hallazgos:
Vía aérea principal permeable. No se observan focos de condensación. Banda parenquimatosa densa en el lóbulo inferior izquierdo. No se observa derrame pleural. Grandes vasos mediastínicos de calibre conservado. Corazón de tamaño normal. Linfonodos mediastínicos e hiliares de tamaño normal. Prótesis mamarias.

Impresión:
Examen sin hallazgos patológicos.